Informe de TC de tórax

Hallazgos:
Artefacto de movimiento respiratorio, que degrada la calidad del estudio. Árbol tráqueo-bronquial principal permeable, con tubo endotraqueal ubicado a 38 mm. Compromiso parenquimatoso pulmonar bilateral, caracterizado por focos de condensación y atelectasia parcial de los lóbulos inferiores y áreas de relleno alveolar y en vidrio esmerilado en los lóbulos superiores de distribución en parche. Engrosamiento septal bilateral. Derrame pleural bilateral leve, con densidad de líquido, de mayor cuantía a izquierda. No se observa linfonodos mediastínicos aumentados de tamaño. Linfonodos axilares aumentados de tamaño el mayor de 23 mm de diámetro mayor a derecha. Grandes vasos mediastínicos de calibre normal, la aorta ascendente mide 32 mm y el tronco de la arteria pulmonar 25 mm. Corazón de tamaño normal. No se observa derrame pericáridco Catéter venoso central derecho con su extremo distal en vena cava superior. Sonda enteral infradiafragmática. Aumento de densidad del tejido adiposo del mediastino y subcutáneo, sugerente de edema. Aumento difuso de tamaño de la glándula tiroides.

Impresión:
Compromiso pulmonar multifocal, que pudiera ser de origen inflamatorio - infeccioso. Signos de edema intersticial pulmonar. Derrame pleural bilateral leve, mayor a izquierda. Linfonodos axilares aumentados de tamaño.